Tomografía computada de tórax
Hallazgos: Examen técnicamente adecuado, con buena opacificación de la arteria pulmonar y sus ramas. No se observan defectos de llene en el árbol arterial pulmonar compatibles con trombos. Tronco de la arteria pulmonar de 23 mm de diámetro. La aorta ascendente mide 31 mm. Cámaras cardiacas de tamaño conservado, con relación VD/VI < 1. Destaca aumento de tamaño de la cámara cardíaca izquierda, asociado a calcificación del anillo valvular aórtico. No se observan linfonodos mediastínicos aumentados de tamaño. Superficies pleurales y pericardio sin alteraciones. Árbol traqueo-bronquial principal permeable. Se observan múltiples nódulos centrolobulillares distribuidos en forma bilateral, con un aparente gradiente apicobasal. Además se observa quistes de hasta 20 mm, en el lóbulo medio, língula y segmento anteromedial del lobulo inferior izquierdo. No se observan imágenes de condensación ni nódulos de aspecto sospechoso. Esqueleto torácico sin lesiones traumáticas ni infiltrativas evidentes.
Impresión: Examen sin evidencias de tromboembolismo pulmonar. Cardiomegalia de predominio del ventrículo izquierdo. Los hallazgos descritos a nivel del parenquima pulmonar pueden estar en contexto de una bronquiolitis respiratoria. Correlacionar con antecedentes clínicos.